Tomografía computada de tórax
Hallazgos: Árbol traqueo-bronquial principal permeable, con leve engrosamiento difuso de la pared bronquial. Enfisema centrolobulillar coalescente y paraseptal, de predominio en ambos lóbulos superiores. Algunas bronquiectasias y bronquiolectasias en base pulmonar derecha. Pulmones sin imágenes de condensación ni nódulos. Superficies pleurales y pericardio sin alteraciones. Defecto diafragmático posterior bilateral con contenido adiposo. Corazón de tamaño normal. Ateromatosis cálcica coronaria. Grandes vasos mediastínicos de trayecto y calibre normales. Ateromatosis cálcica aórtica y de vasos supraaórticos. Defecto no oclusivo lineal en rama segmentaria del lóbulo inferior izquierdo, con aspecto de secuelas de tromboembolismo no reciente. Algunos linfonodos prevasculares, paratraqueales inferiores derechos e hiliar derecho, menores de 10 mm. No se observan lesiones óseas infiltrativas. Hemangioma del cuerpo vertebral de T5. Cambios degenerativos de la columna dorsal. Quistes renales bilaterales.
Impresión: Sin evidencia de diseminación torácica. Pequeño defecto no oclusivo en arteria pulmonar, secuela de tromboembolismo no reciente. Enfisema pulmonar coalescente. Ateromatosis aortocoronaria y de vasos supraaórticos.